INFORME DE TC DE TÓRAX
DESCRIPCIÓN DE HALLAZGOS: En el territorio vascular pulmonar no se observan defectos de llene que sugieran tromboembolismo. El tronco de la arteria pulmonar principal mide 25 mm. Corazón de tamaño normal. La relación ventrículo derecho - ventrículo izquierdo es menor de 1. Aorta torácica de calibre conservado. Linfonodos hiliares y mediastínicos normales. Focos de condensación de morfología triangular y de base pleural en el segmento lingular inferior. Leve condensación basal posterior izquierda y opacidad del aspecto atelectásico bi basal. Discreto derrame pleural izquierdo. No se identifican lesiones óseas.
IMPRESIÓN: Focos de condensación de base pleural en la língula que plantea el diagnóstico diferencial entre proceso infeccioso y un infarto pulmonar entre otras causas. Leve condensación basal posterior izquierda y bandas atelectásicas bi basales. Discreto derrame pleural izquierdo. Se sugiere controlar